INFORME DE TC DE TÓRAX

DESCRIPCIÓN DE HALLAZGOS:
Tráquea y bronquios principales permeables. No se identifican imágenes de condensación ni nódulos pulmonares de aspecto sospechoso. Superficies pleurales y pericardio sin alteraciones. Grandes vasos mediastínicos de calibre y trayecto normales. Corazón de tamaño normal. No se observan adenopatías mediastínicas. Esqueleto torácico sin lesiones de aspecto destructivo ni infiltrativo evidentes.

IMPRESIÓN DIAGNÓSTICA:
Examen sin hallazgos patológicos significativos.